Tomografía computada de tórax

Hallazgos:
Árbol traqueo bronquial principal permeable. Parénquima pulmonar de estructura conservada, sin focos de condensación. Atelectasia basal izquierda. Nódulo sólido de 13 mm en segmento anterior de LSD, éste engloba los 2 nodulos descritos en examen previo, lo que representa aumento de su tamaño. Nódulo calcificado de 7 mm en segmento apicoposterior de LSI, sin cambios con examen previo. Se observa otro nódulo de 3 mm. No se visualiza nódulo en segmento superior de LII visto anteriormente. Superficies pleurales sin alteraciones. Grandes vasos mediastínicos de calibre normal. Calcificaciones parietales aórticas. Corazón de tamaño normal. Calcificaciones parietales coronarias. Pericardio sin alteraciones. Linfonodos calcificados paratraqueales superiores, periaórticos, aortopulmonares, sin cambios con examen previo.

Impresión:
Aumento de tamaño de nodulos del LSD, los que se han fusionado en una lesion de 13 mm., aparicion de un nodulo en LSI. Ya no es visible el nodulo de LII. Enfermedad granulomatosa antigua con un granuloma en LSI y linfonodos mediastinicos calcificados.